Hallazgos:
Árbol traqueo-bronquial principal permeable. Focos de condensación y vidrio esmerilado de distribución peribroncovascular en língula, LSD y LID. Moderado derrame pleural derecho, sin signos sugerentes de loculación. Atelectasia pasiva del los segmentos pulmonares adyacentes. Corazón de tamaño normal. Prótesis valvular mitral y ateromatosis coronaria. Grandes vasos mediastínicos de trayecto y calibre normales. Ateromatosis cálcica de la aorta. Adenopatía hiliar izquierda de 16 mm, sin cambios respecto a estudio previo. Suturas de alambre en esternón. IIncidentalmente se observan signos de daño hepátiico crónico y colelitiasis.

Impresión:
Focos de condensación bilaterales. Moderado derrame pleural derecho.Atelectasia pasiva asociada. Ateromatosis aorto coronaria. Signos de daño hepático crónico. Colelitiasis.